Hallazgos: Tráquea y bronquios principales permeables y de calibre conservado. No se observan nódulos pulmonares ni signos de enfermedad intersticial. Superficies pleurales normales, sin engrosamientos nodulares ni derrame. Grandes vasos de configuración y calibre conservado. Corazón de tamaño normal. No se observan linfonodos hiliares o mediastínicos aumentados de tamaño. Glándulas suprarrenales normales.
Impresión: Examen sin evidencias de diseminación secundaria intratorácica.